Tomografía computada de tórax
Hallazgos: Árbol traqueo-bronquial principal permeable, con discreto engrosamiento bronquial difuso. Pulmones parcialmente insuflados, con atelectásias subsegmentarias bibasales. Finas opacidades reticulares bibasales subpleurales y opacidades parenquimatosas en banda en segmentos basales posteriores de aspecto cicatricial, asociado a algunas bronquiectasias por tracción. No se observan imágenes de condensación ni nódulos sospechosos. Superficies pleurales y pericardio sin alteraciones. Corazón de tamaño normal. Grandes vasos mediastínicos de trayecto y calibre conservados.. Numerosas adenopatías mediastínicas de hasta 20 mm, en espacios prevascular, paratraqueales, subcarinales, supra e infraclaviculares, también perihiliares y retrocrurales. Nótese una adenopatía supraclavicular izquierda de 20 mm. Esqueleto torácico sin lesiones traumáticas ni infiltrativas evidentes, con cambios degenerativos en columna dorsal baja.
Impresión diagnóstica: Numerosas adenopatías hiliares, mediastínicas, supraclaviculares según lo descrito, sugerentes de síndrome linfoproliferativo. Finas opacidades reticulares y parenquimatosas en banda en bases pulmonares asociado a bronquiectasias por tracción, de aspecto cicatricial.